TOMOGRAFÍA COMPUTADA DE TÓRAX
HALLAZGOS: Árbol tráqueo-bronquial principal permeable. Grandes vasos mediastínicos de trayecto y calibre normal. Moderado derrame pleural derecho, con condensación atelectásica de segmentos basales de LID, sin cambios Leve derrame pleural izquierdo, con condensación atelectásica de segmentos basales de LII, de menor cuantía a estudio previo. Actualmente no se observa neumotórax. No se observa linfonodos mediastínicos aumentados de tamaño. Corazón de tamaño normal.
IMPRESIÓN: Moderado derrame pleural derecho, sin cambios Leve derrame pleural izquierdo, de menor cuantía a estudio previo. Condensación y atelectásia de segmentos basales de ambos lóbulos inferiores en relación al derrame. Resolución del neumotórax marginal derecho.